Hallazgos: Buena representación de arteria pulmonar y sus ramas lobares y segmentarias. Se observa a nivel de la arteria interlobar izquierda y en la trifurcación de esta misma pequeños defectos de llene que no ocupan todo el lumen arterial compatibles con pequeños trombos. El resto de las ramas son permeables, de calibre y trayecto conservados, sin imágenes intraluminales sugerentes de trombos. Aorta de trayecto y calibre normales Cavidades cardíacas de características habituales. No observo linfonodos mediastinicos aumentados de tamaño. Tráquea y bronquios principales permeables. Parénquima pulmonar sin alteraciones. Se observan al menos 3 masas en la mama izquierda de 40, 52 y 90 mm aproximadamente, una exofitica y que retrae los planos cutáneos. Las tres contactan e impresionan infiltrar el músculo pectoral mayor.
Impresión: Imágenes compatibles con trombor en arteria interlobar y en el origen de arterias para los segmentos basal antero-medial, lateral y posterior del lóbulo inferior izquierdo. Masas de aspecto neoplásico en mama izquierda, que se sugieren estudiar de forma dirigida.